Antecedentes: Síndrome febril. Enfermedad estafilocócica diseminada. Estudio es de nueva síndrome febril. Comparación: Examen del 15 agosto de 2019.
Hallazgos: Cánula traqueal bien situada. Las imágenes nodulares de embolia aséptica en general han disminuido levemente de tamaño y no han aparecido otras. La opacidades en vidrio esmerilado en lóbulos superiores se observan de leve mayor densidad. Las escasas imágenes de relleno alveolar no varían. No se han agregado focos de condensación. El derrame pleural derecho ha disminuido levemente al igual que la atelectasia pulmonar adyacente. El derrame izquierdo es de similar cuantía con atelectasia casi completa en el lóbulo inferior. Catéter venoso en vena cava superior. No se observan signos de trombosis. Corazón y grandes vasos sin cambios. Leve aumento de tamaño de linfonodos mediastínicos. Estructura ósea sin lesiones. Persisten cambios inflamatorios articulares en el hombro derecho. Ha disminuido la colección del hombro derecho, actualmente con un grosor no mayor de 8 mm.
Impresión: Disminución leve de tamaño de las imágenes de embolia séptica. Leve mayor densidad de las opacidades en vidrio esmerilado de aspecto inflamatorio, pero sin aparición de focos de relleno alveolar. Derrame pleural bilateral de leve menor cuantía a derecha. Disminución de la colección de la región del hombro derecho.